Descripción de hallazgos: Numerosos nódulos pulmonares bilaterales. No han variado de tamaño en forma significativa con respecto a control previo del 15.02.2010. No se han agregado nuevos nódulos pulmonares. El árbol traqueo bronquial principal se observa permeable. Las estructuras vasculares mediastínicas no presentan alteraciones. No observo linfonodos mediastínicos aumentados de tamaño. Corazón de tamaño normal.
Impresión: Nódulos pulmonares bilaterales compatibles con metástasis, sin cambios significativos de tamaño.